TC de tórax
Hallazgos: Tráquea y bronquios principales de bifurcación de calibre normal, permeables. No se han agregado lesiones nodulares pulmonares ni focos de condensación. Persiste granuloma calcificado de 1 mm en lóbulo inferior izquierdo. Ha disminuido las opacidades en vidrio esmerilado de las bases pulmonares, persistiendo un leve retículo subpleural bilateral. Cisura accesoria basal en lóbulo inferior derecho. Banda parenquimatosa atelectásica subsegmentaria en lóbulo inferior izquierdo. Superficies pleurales normales. Corazón de tamaño normal. Calcificaciones valvulares aórtica y en arterias coronarias. Arteria pulmonar de calibre normal. Aorta de calibre y trayecto normales. Múltiples placas de ateroma complejas en la aorta descendente. No se identifican adenopatías mediastínicas o hiliares. Glándula tiroides con nódulo de 14 mm hipodensa en el lóbulo tiroideo izquierdo. No se identifican lesiones óseas de carácter destructivo. Leve cambio degenerativo de la columna dorsal.
Impresión: Control Ca de páncreas. Examen sin evidencias de compromiso metastásico por su enfermedad de base. Leve disminución del compromiso inflamatorio pulmonar basal respecto del control tomográfico previo. Resto del examen sin variación.